HALLAZGOS:
Arbol traqueobronquial principal permeable. Nódulo de 7 mm de diámetro en el segmento superior del lóbulo inferior izquierdo con calcificaciones en su espesor centrales y zonas hipodensas con densidad en rango adiposo. No se observa foco de condensación. No se observa linfonodos mediastínicos aumentados de tamaño. Las estructuras vasculares mediastínicas no presentan alteraciones. Cámaras cardiacas de tamaño normal. No se observa derrame pleural.

IMPRESIÓN DIAGNÓSTICA:
Nódulo pulmonar del lóbulo inferior izquierdo. Sus características morfológicas sugieren un hamartoma.